Tomografía computada de tórax
Descripción de hallazgos: Adenopatías mediastínicas, las mayores de hasta 13 mm paratraqueales bilaterales, sin cambios. Adenopatías hiliares bilaterales dispuestas en conglomerados, las mayores de hasta 26 mm, sin variaciones. Árbol tráqueo-bronquial principal permeable, con disminución de calibre del bronquio del lóbulo inferior izquierdo secundario a compresión extrínseca por las adenopatías hiliares descritas. Grandes vasos mediastínicos de trayecto y calibre normales, con placas de ateroma calcificadas en la aorta. Múltiples nódulos bilaterales de distribución al azar, los mayores de 12 mm en los segmentos superior del lóbulo inferior derecho y anterior del lóbulo superior izquierdo, que no muestran variaciones significativas de tamaño respecto a TC previa. Tenues opacidades centrolobulillares en los segmentos anterior y posterior de lóbulo superior derecho. Pequeños focos de enfisema paraseptal y centrolobulillar bilaterales. No se observa derrame pleural. Corazón de tamaño normal.
Impresión: Nódulo pulmonares bilaterales compatibles con implantes secundarios, sin variaciones significativas respecto a TC previa. La aparicion de densidades centrolobulillares en los segmentos mencionados puede corresponder a compromiso inflamatorio/infeccioso de la vía aérea pequeña vs metástasis intravasculares. Adenopatías mediastínicas e hiliares estables. Ateromatosis cálcica aórtica.